TC DE TÓRAX

HALLAZGOS:
Árbol traqueo-bronquial principal permeable. Pulmones adecuadamente insuflados, sin nódulos sospechosos evidentes. Focos parcheados de opacidades en vidrio esmerilado, algunas condensantes, de predominio en segmentos posteriores y bibasales. Superficies pleurales y pericardio sin alteraciones. Corazón de tamaño normal. Grandes vasos mediastínicos de trayecto y calibre normales. No se observan linfonodos mediastínicos ni axilares aumentados de tamaño. Esqueleto torácico sin lesiones infiltrativas ni traumáticas.

IMPRESIÓN:
Hallazgos tomográficos altamente sugerentes de neumonía por COVID-19.